Tomografía computada de tórax
Hallazgos: Se obtiene contraste adecuado de la arteria pulmonar y sus ramas hasta nivel segmentario. Tronco de la arteria pulmonar de calibre normal. Pequeño defecto central no oclusivo en rama del segmento basal posterior del lóbulo inferior derecho. Relación VD/VI menor a 1. Aorta elongada y con algunas calcificaciones parietales a nivel del arco. Foco de condensación en ambos lóbulos inferiores con componente atelectásico. Derrame pleural de escasa cuantía a derecha. Cánula de traqueotomía en posición adecuada. Sonda transesofágica avanzada hasta estómago. Nódulo de 7 mm en el lóbulo medio (imagen 156).
Impresión: Pequeño trombo segmentario en lóbulo inferior derecho, sin evidencia de sobrecarga del VD.